TC de tórax
Hallazgos: Árbol traqueo-bronquial principal permeable. Opacidades parcheadas en vidrio esmerilado en ambos campos pulmonares, en contexto de imágenes con espiración. Nódulo pulmonar de 8 mm en el segmento basal superior del lóbulo inferior izquierdo (imagen 153). Atelectasias subsegmentarias bibasales. Finas bandas atelectásicas en el segmento ápico posterior de lóbulo superior izquierdo. Leve derrame pleural izquierdo. No se observa neumotórax. Corazón de tamaño normal. Grandes vasos mediastínicos de calibre normal .Origen común de la arteria subclavia derecha y el tronco arterial braquiocefálico, como variante anatómica. No se observan adenopatías mediastínicas aumentadas de tamaño. No se identifican lesiones óseas destructivas.
Impresión diagnóstica: Nódulo pulmonar en el lóbulo inferior izquierdo, indeterminado. Leve derrame pleural basal izquierdo.